TOMOGRAFÍA COMPUTADA DE TÓRAX
DESCRIPCIÓN DE HALLAZGOS: Vía aérea central permeable. No se observa focos de condensación. Persisten múltiples nódulos pulmonares sólidos bilaterales, varios de ellos cavitados, el de mayor tamaño subpleural en segmento posterior del lóbulo superior izquierdo, de 24 mm. En comparación con examen previo, la mayoría ha aumentado de tamaño. Nódulo en vidrio esmerilado de 13 mm en segmento posterior del lóbulo superior derecho sin cambios. No se observa derrame pleural ni neumotórax. Grandes vasos mediastínicos de calibre normal. Corazón de tamaño normal. No se observa derrame pericárdico. Calcificaciones de arterias coronarias. Linfonodos paratraqueales inferiores y subaórticos menores de 10 mm. Linfonodos periesofágicos de hasta 12 mm. Glándula tiroides aumentada de tamaño con nódulos hipodensos, algunos de ellos con calcificaciones difusas. Engrosamiento parietal neoplásico de esófago distal y región cardial, con endoprótesis con extremo distal en cámara gástrica y dilatación hacia proximal. Pequeña imagen esclerótica en glenoides izquierda, sin cambios con respecto a examen previo. Aumento de tamaño de la glándula tiroides, con algunos nódulos hipodensos parcialmente calcificados. Pequeño engrosamiento focal cortical del 5to arco costal anterior derecho, posiblemente secuela traumática.
IMPRESIÓN DIAGNÓSTICA: Nódulos pulmonares bilaterales compatibles con implantes secundarios, de mayor tamaño respecto a examen previo. Engrosamiento parietal neoplásico gástrico y de esófago distal, con adenopatías regionales y endoprótesis bien situada. Bocio nodular. Ateromatosis cálcica de arterias coronarias.